Hallazgos:
Hígado disminuido de tamaño, de superficie nodular. Tráquea y bronquios principales permeables. Atelectasia prácticamente completa del lóbulo inferior izquierdo, en relación a derrame, sin embargo en su espesor no se reconoce áreas tumefactas y la densidad del parénquima atelectásico es homogénea. Foco mal delimitado de aumento de la densidad peribronquial en segmento anterior del lóbulo superior izquierdo. En el campo pulmonar derecho se ve varios nódulos pulmonares, un nódulo de 5 mm. subpleural en el segmento anterior del lóbulo superior, nódulo de 6 mm. subpleural en segmento lateral del lóbulo medio . Nódulos menores de 4 mm. subpleural en segmentos basales del lóbulo inferior derecho. En el mediastino anterior, por delante de la aorta ascendente y tronco de la arteria pulmonar hay una masa de forma irregular, y bordes poco delimitados, que mide aproximadamente 7.4 cm., presenta realce tras la administración de contraste. Hacia caudal y anterior el tejido adiposo epipericárdico aparece aumentado de densidad de forma nodular. Adenopatías mediastínicas sub-aórticas, paratraqueales inferiores. Corazón de tamaño normal, calcificaciones en el plano valvular aórtico, extensa calcificación coronaria. Aorta torácica de calibre normal, con calcificación parietal especialmente en el arco y segmento descendente. Vena cava superior de calibre normal, permeable.

Impresión:
Lesión de aspecto neoplásica del mediastino anterosuperior cuyas características sugieren timoma invasivo, con extensión por contiguidad al tejido adiposo epipericárdico, y derrame pleural izquierdo secundarios. Adenopatías mediastínicas. Ateromatosis aórtica y acentuada ateromatosis coronaria. Signos de daño hepático crónico.